TOMOGRAFÍA COMPUTADA DE TÓRAX

HALLAZGOS:
Pulmón derecho disminuido de volumen (lobectomía superior y media). Pulmón izquierdo adecuadamente insuflado. Árbol tráqueo bronquial principal permeable. No se observa bronquiectasias. Como variante anatómica se observa un arco aórtico derecho, con arteria subclavia izquierda aberrante. Leve ateromatosis cálcica a nivel del arco aórtico. No se observa dilatación de arterias bronquiales. Parénquima pulmonar de características tomográficas conservadas. No se observan focos de condensación ni derrame pleural.

IMPRESIÓN DIAGNÓSTICA:
Arco aortico a la derecha con arteria subclavia aberrante como variante anatomica. Leve ateromatosis calcica aortica. /addendum 3/23/2010 Addendum escrito por: Addendum: Se reevalúa examen en reunión clínica, identificándose imagen ovalada paracardiaca inferior derecha de aproximadamente 7 cm en el eje craneo caudal y 2,7 cm de diámetro transverso , con una pared fina bien definida y contenido denso que no realza con el medio de contraste y algunas zonas de atenuación en el rango de tejido graso. No es posible precisar la naturaleza de esta imagen, pero dado el antecedente de cirugía de quistes hidatídicos, es probable que corresponda a cambios post quirúrgicos .